Hallazgos: Tráquea y bronquios principales permeables. Engrosamiento bronquial difuso. Opacidad en vidrio esmerilado subpleural bilateral en lóbulos inferiores, sin cambios. Nódulos pulmonares en vidrio esmerilado de 5 mm en segmento superior del lóbulo inferior derecho (imagen 112) y en língula (imagen 158), sin cambios. Nódulos sólidos menores de 3 mm bilaterales y uno de mayor tamaño de 5 mm lingular (imagen 131), sin cambios. No se observa condensación. Enfisema centroacinar y paraseptal, de predominio en lóbulos superiores y segmentos superiores de ambos lóbulos inferiores, sin cambios significativos. Placas calcificadas en aorta y vasos supraaórticos. Corazón de tamaño conservado. Calcificaciones en vasos coronarios. Stents en arteria coronaria derecha. Superficies pleurales y pericardio sin alteraciones. No se identifican adenopatías mediastínicas. Esqueleto torácico sin lesiones de aspecto destructivo ni infiltrativo evidentes.
Impresión: Nódulos pulmonares subsólidos y sólido estables. Moderado enfisema pulmonar. Ateromatosis aortocoronaria y de vasos supraaórticos.